Informe de TC de tórax
Hallazgos: Árbol traqueo-bronquial principal permeable. Pulmones adecuadamente insuflados, sin imágenes de condensación ni nódulos sospechosos. Superficies pleurales y pericardio sin alteraciones. Corazón de tamaño normal. Grandes vasos mediastínicos de trayecto y calibre normales. No se observa linfonodos mediastínicos aumentados de tamaño. Tiroides de tamaño normal, con dos pequeños nódulos menores de 4 mm a derecha. Nódulos hiperdensos de hasta 5 mm mamarios derechos. No se ibserva lesiones traumáticas ni infiltrativas evidentes. Engrosamiento difuso de la pared gástrica similar a TC previo. Medio de contraste en lumen yeyunal residual.
Impresión: Examen sin evidencias de diseminación del primario conocido. Pequeños nódulos tiroideos derechos. Pequeños nódulos de mama derecha.